Tomografía computada de tórax
Hallazgos: Árbol tráqueo-bronquial principal permeable. Grandes vasos mediastínicos de trayecto y calibre normal. Calcificaciones parietales en arco aortico. En segmento posterior del lobulo superior derecho existe masa de contornos espiculados y con cavitaciones centrales de 46 x 36 mm de diámetro, con amplio contacto con la superficie pleural y signos sugerentes de invasión de la pared. El arco costal adyacente a la masa presenta una fractura. . No se observan nódulos adyacentes. Extenso enfisema paraseptal y centroacinar bilateral. No se observa derrame pleural. Linfonodo subcarinal aumentado de tamaño (14 mm) con centro hipodenso sin variaciones. Linfonodos hiliares aumentados de tamaño (9 mm). sin variaciones. Linfonodo paravertebral derecho de 15 mm. sin variaciones. Zonas de engrosamiento pleural bilateral, de superficie nodular, menor de 1 cm de espesor. Corazón de tamaño normal. Hernia hiatal por deslizamiento, con ascenso del fondo gástrico. En cortes altos de abdomen destaca lesión hipodensa en segmento VI hepático.
Impresión: Control de Neoplasia pulmonar del lobulo superior derecho, sin variaciones con respecto a control previo. Enfisema paraseptal y centroacinar. Hernia hiatal por deslizamiento.